TC de tórax

Hallazgos:
Catéter venoso central con extremo distal en vena cava superior. Traquea y bronquios principales permeables, de calibre conservado. Leve engrosamiento peribronquial y de septos interlobulillares en segmentos basales de lóbulos inferiores. Condensación atelectásica subsegmentaria basal posterior derecha. Leve derrame pleural bilateral mayor a derecha. Nódulos sólidos bilaterales de hasta 3 mm Vasos mediastínicos de calibre conservado. Arteria pulmonar mide 25 mm, la aorta ascendente 30 mm y la descendente 27 mm. Escasas calcificaciones parietales aórticas. No se observan linfonodos mediastínicos, hiliares ni parietales aumentadas de tamaño. Corazón de tamaño normal. Leve cantidad de líquido pericárdico, Estructura ósea sin alteraciones significativas. Leve esplenomegalia.

Impresión:
Leve derrame pleural bilateral, mayor a derecha. Condensacion atelectasica basal derecha. Pequeños nodulos pulmonares de naturaleza indeterminada. Leve derame pericárdico. Leve esplenomegalia.